TC DE TÓRAX

HALLAZGOS:
Aorta de trayecto y calibre conservado en todos sus segmentos, sin engrosamientos parietales que sugieran disección ni hematoma intramural. Ateromatosis aórtica con placas calcificadas y no calcificadas aorta ascendente, arco aórtico y aorta descendente. Placa ulcerada con trombo parietal adyacente en aorta descendente a nivel de T10. Tronco de la arteria pulmonar mide 27 mm. No se observan defectos de llene de la arteria pulmonar y sus ramas sugerentes de trombo. Cámaras cardíacas de tamaño conservado, con relación VD - VI menor a 1. Leve cantidad de líquido pericárdico. Calcificación de arterias coronarias. Linfonodos mediastínicos paratraqueales superiores e inferiores y subcarinales que miden hasta 11 mm. Árbol traqueo-bronquial principal permeable. Examen pulmonar con artefactos por movimiento respiratorio. No se observa focos de condensación. Opacidades hipoventilatorias posteriores bilaterales. Enfisema de predominio paraseptal en los lóbulos superiores. Esqueleto torácico sin lesiones traumáticas ni destructivas. Calcificaciones en el fondo vesicular que puede corresponder a litiasis o calcificaciones parietales.

IMPRESIÓN:
Examen sin signos de síndrome aórtico agudo. Ateromatosis aorto-coronario. Placa de ateroma compleja en la aorta descendente. Enfisema pulmonar. Leve derrame pericárdico.